Tomografía computada de tórax
Descripción de hallazgos: Artefacto de movimiento respiratorio. Tráquea y bronquios fuentes permeables, con algunas secreciones hacia su periferia. Ocupación casi completa del lumen del bronquio intermedio por secreciones, con extensión a bronquios segmentarios y subsegmentarios del lóbulo medio y lóbulo inferior. Engrosamiento bilateral de las paredes bronquiales. Extenso enfisema centrolobulillar y paraseptal bilateral. Foco de condensación en la periferia del lóbulo inferior derecho. Densidades nodulares centrolobulillares en lóbulo medio, língula y lóbulos inferiores. Algunos nódulos pulmonares bilaterales menores de 4 mm, gran parte de ellos calcificados. No se observa derrame pleural ni neumotórax. Focos de engrosamiento pleural apical bilateral de aspecto residual. Aorta torácica con extensas placas de ateroma parietales calcificadas y en troncos supraaórticos. La aorta ascendente mide 45 mm. Tronco de la arteria pulmonar y ramas principales aumentadas de calibre, mide 36 mm. Corazón de tamaño conservado, con extensas calcificaciones en arterias coronarias y planos valvulares aórtico y mitral. Discreto engrosamiento pericárdico. Linfonodos mediastínicos bilaterales menores de 10 mm, algunos calcificados. Pequeña hernia hiatal por deslizamiento.
Impresión: Foco de condensación del lóbulo inferior derecho y densidades nodulares centrolobulillares pulmonares bilaterales, posiblemente de naturaleza infecciosa. Obstrucción por secreciones del bronquio intermedio derecho. Extenso enfisema pulmonar. Ateromatosis cálcica aórtica, de troncos supraaórticos y de arterias coronarias. Dilatación de la aorta ascendente. Aumento de calibre de la arteria pulmonar, hallazgo que puede traducir cierto grado de hipertensión pulmonar. Nódulos pulmonares bilaterales, la mayoría calcificados, posiblemente secuelas de enfermedad granulomatosa.